TC DE TÓRAX
HALLAZGOS: Árbol traqueo-bronquial principal permeable. Leve engrosamiento de la pared bronquial, de forma difusa. No se observan focos de condensación. Nódulo de 6 mm en el segmento anterior del lóbulo superior derecho (imagen 92 serie 2). Nódulo cisural izquierdo de 4 mm (imagen 128 serie 2) Leve enfisema pulmonar de predominio paraseptal más evidente en ambos ápices. Quistes pulmonares aislados de hasta 11 mm. No se observa derrame pleural. Corazón globalmente aumentado de tamaño. No se observa derrame pericárdico. Grandes vasos mediastínicos de trayecto y calibre normales. Ateromatosis aorta. No se observan adenopatías mediastínicas. Cambios degenerativos de la columna dorsal.
IMPRESIÓN: Leve engrosamiento de la pared bronquial, inespecífico. Leve enfisema pulmonar paraseptal. Cardiomegalia. Nódulos pulmonares bilaterales de naturaleza indeterminada. Ateromatosis aórtica